Informe de TC de tórax

Hallazgos:
Examen técnicamente adecuado, con buena opacificación de la arteria pulmonar y sus ramas. Dilatación y defecto de llene central para arteria segmentaria apical del lóbulo superior derecho, y otro en el segmento anteromedial del lóbulo inferior izquierdo, compatible con trombos. Tronco de la arteria pulmonar de 27 mm de diámetro. Cámaras cardiacas de tamaño conservado, con relación VD/VI < 1. Grandes vasos mediastínicos de calibre conservados. Tortuosidad de ambas arterias carótidas y aorta descendente. Ateromatosis cálcica aortica. Linfonodo mediatinicos paratraqueales inferiores y subcarinales aumentados de tamaño. Algunos linfonodos calcificados. Derrame pleural bilateral de densidad liquida, leve-moderada a derecha, con algunas burbujas y laminar a izquierda. Leve derrame pericardico. Ateromatosis cálcica de la arteria descendente anterior y coronaria derecha Severo neumotórax derecho, con desviación de estructuras mediastínicas hacia contralateral. Leve neumomediastino. Árbol traqueo-bronquial principal permeable. Atelectasia pasiva parcial del lóbulo inferior derecho. Atelectasia subsegmentarias basales posteriores izquierdas. No se observa imágenes de condensación ni nódulos de aspecto sospechoso. Tubo de drenaje pleural ingresando por vía intercostal entre el 6° y 7° arco costal anterior derecho, con extremo distal en parénquima pulmonar. Se identifica contenido hipodenso endoluminal. Reservorio de quimioterapia sobre el musculo pectoral mayor derecho, con extremo distal de catéter en vena cava superior. Catéter venoso central con extremo distal en vena cava superior. Secuela de fractura antigua en el 4° arco costal anterior izquierdo. No se observa lesiones óseas infiltrativas. Moderado enfisema de partes blandas en la pared torácica derecha. En las imágenes del abdomen superior se identifica cambios post-quirurgicos de segmectomia hepática Leve neumoperitoneo.

Impresión diagnóstica:
Tromboembolismo pulmonar bilateral de aspecto agudo, sin signos de sobrecarga del VD. Neumotórax a tensión. Tubo pleural con extremo distal en parénquima pulmonar. Atelectasia parcial del lóbulo inferior derecho. Derrame pleural bilateral leve-moderado a derecha y laminar a izquierda. Leve neumomediastino Leve neumoperitoneo Leve derrame pericardico. Leve enfisema de partes blandas. Ateromatosis aortocoronaria.